Informe de TC de tórax
Descripción de hallazgos: Tubo traqueal bien posicionado. Tráquea y bronquios principales permeables. En el presente control los pulmones se observa mejor insuflados, y ha disminuido atelectasia de los lóbulos inferiores. Se ha hecho evidente opacidades alargadas en segmento superior del lóbulo inferior derecho. El derrame pleural derecho ha disminuido en forma significativa, se observa drenaje multi proposito a nivel de la base pulmonar derecha. En la cavidad pleural izquierda se observa también un drenaje multi propósito. Corazón de tamaño normal. Aorta torácica de calibre conservado. La arteria pulmonar se ve dilatada a 36 mm. Pequeño defecto neto no oclusivo en rama segmentaria de lóbulo medio, compatible con tromboembolismo. Vía venosa yugular derecha con extremo distal en vena cava superior. Vías venosas yugular y subclavia izquierdas con extremo en vena cava superior. En el presente control no se observa hematomas pectorales ni signos de sangrado activo en el tórax, persiste extenso edema de tejido celular subcutáneo y tejido adiposo visceral.
Impresión: Pequeño tromboembolismo pulmonar no oclusivo sin signos de sobrecarga del VD. Disminución del derrame pleural derecho. Aparición de opacidad alargadas en lóbulo inferior derecho que puede corresponder a relleno alveolar. Persiste extenso edema generalizado según lo descrito.